HALLAZGOS: Tráquea y bronquios principales permeables. Opacidades subpleurales lineales en áreas dependientes, inespecíficas. No se observan focos de condensación pulmonar ni nódulos mayores de 4 mm. Superficies pleurales y pericardio sin alteraciones. Corazón de tamaño normal. Grandes vasos mediastínicos de trayecto y calibre normales. No se observan linfonodos mediastínicos mayores de 10 mm. Esqueleto torácico sin lesiones traumáticas ni destructivas.
IMPRESIÓN DIAGNÓSTICA: Opacidades subpleurales en áreas dependientes, posiblemente hipoventilatorias.